DESCRIPCIÓN DE HALLAZGOS:
Árbol tráqueo bronquial principal permeable. Grandes vasos mediastínicos de trayecto y calibre normal, con calcificaciones parietales aórticas. Pulmones adecuadamente insuflados sin imágenes de condensación. Nódulos en el lóbulo superior derecho y lóbulo medio vistos en examen previo, permanecen sin cambios. En los segmentos basales izquierdos se observan varios nódulos centrolobulillares en vidrio esmerilado, agrupados, que no se visualizaban en examen previo, sugerente de un compromiso inflamatorio. Leve enfisema paraseptal y centro lobulillar. Los otros linfonodos vistos en examen previo permanecen sin cambios. Nuevo linfonodo mediastínico retrocurral derecho de 7mm de diámetro menor. No se observa derrame pleural ni neumotórax. Corazón de tamaño normal. No se observa derrame pericárdico.

IMPRESIÓN DIAGNÓSTICA:
Nuevo nódulo de 4mm en el segmento posterior del lóbulo superior izquierdo. Pequeñas opacidades nodulares y engrosamiento bronquial basal izquierdo de aspecto inflamatorio. Resto del examen sin cambios.